Tomografía computada de tórax
Hallazgos: Examen técnicamente adecuado, con buena opacificación de la arteria pulmonar y sus ramas. Defecto de llenado parcial central en la rama para el lóbulo inferior derecho, con extensión hacia las ramas segmentarias, compatible con trombo. Tronco de la arteria pulmonar de 29 mm de diámetro. Cámaras cardiacas de tamaño conservado, con relación VD/VI < 1. Calcificación en arterias coronarias y en el plano valvular aórtico. Grandes vasos mediastínicos de trayecto y calibre normales. Ateromatosis parcialmente calcificada del arco aórtico. No se observan linfonodos mediastínicos aumentados de tamaño. Superficies pleurales y pericardio sin alteraciones. Árbol traqueo-bronquial principal permeable. Extensos focos de condensación que comprometen el segmento posterior del LSD y los segmentos superiores y basales posteriores de ambos lóbulos inferiores. En el resto de los segmentos pulmonares se observan pequeños focos de condensación y algunos en vidrio esmerilado con engrosamiento septal en patrón en empedrado. Esqueleto torácico sin lesiones traumáticas ni infiltrativas evidentes.
Impresión: Tromboembolía pulmonar aguda lobar inferior derecho, sin signos de sobrecarga ventricular derecha. Neumonía multifocal con patrón indeterminado para COVID-19. Ateromatosis aortocoronaria.